Informe de TC de tórax
Descripción de hallazgos: Árbol traqueo-bronquial principal permeable. Patron de atenuación en mosaico por redistribución vascular y escasos estigmas de patología de la vía aérea. No se observa nódulos pulmonares. Regresión del derrame pleural descrito en examen previo. Persiste derrame pericárdico anteriormente descrito. Corazón de tamaño normal. Grandes vasos mediastínicos de trayecto y calibre normales. No se observan linfonodos mediastínicos aumentados de tamaño. Esqueleto torácico sin lesiones
Impresión: Sin evidencias de diseminación macroscópica de su enfermedad de base. Signos de enfermedad de la via aérea pequeña.